Informe de TC de tórax
Hallazgos: Árbol traqueo-bronquial principal permeable. Atelectasias subsegmentaria basales derechas. Ascenso del hemidiafragma izquierdo, asociado a atelectasias pasivas en los segmentos basales de lóbulo inferior izquierdo y del segmento lingular superior del lóbulo superior del mismo lado. Pequeño quiste pulmonar en el segmento apicoposterior del lóbulo superior izquierdo No se observa derrame pleural. Corazón de tamaño normal. No se observa derrame pericárdico. Grandes vasos mediastínicos de trayecto y calibre normales. No se observan linfonodos mediastínicos aumentados de tamaño. Esqueleto torácico sin lesiones.
Impresión diagnóstica: Atelectasias pasivas izquierdas. Ascenso del hemidiafragma izquierdo. Quiste pulmonar a izquierda.